Tomografía computada de tórax

Hallazgos:
Vía aérea principal permeable. Secreciones en tráquea y bronquio fuente izquierdo. Han disminuido las opacidades en vidrio esmerilado bilateral multifocales, especialmente las de los lóbulos inferiores, persistiendo algunas con patrón "en empedrado" en los lóbulos superiores y segmentos superiores de los lóbulos inferiores. Engrosamiento septal difuso bilateral asociado a leve engrosamiento del intersticio axial. No se observa derrame pleural ni neumotórax Grandes vasos del mediastino permeables y de calibre conservado. Calcificaciones parietales aórticas. Corazón de tamaño normal. Calcificaciones del anillo mitral. No se observa derrame pericárdico. Linfonodos mediastínicos de tamaño normal. Hernia hiatal con ascenso del fondo gástrico al tórax. Varices adyacentes al esófago distal y estómago. Catéter central derecho con extremo distal en vena cava superior. Sonda enteral avanzada a abdomen. Esqueleto torácico sin lesiones destructivas.

Impresión diagnóstica:
Disminución del compromiso alveolar multifocal. Signos de edema intersticial. Hernia hiatal. Varices esofagogástricas.